TC de tórax

Hallazgos:
Tráquea y bronquios fuentes permeables. Presencia de tubo de traqueostomía bien situado. Grandes vasos mediastínicos de trayecto y calibre conservados. Calcificaciones parietales en el arco aórtico. Pulmones hipoinsuflados. Extenso derrame pleural bilateral mayor a derecha, que impresiona no estar loculado. Focos de condensación atelectásica asociados a opacidades en vidrio esmerilado, que comprometen ambos campos pulmonares, de predominio en lóbulos inferiores y con respeto parcial del lóbulo medio. Linfonodos mediastínicos de tamaño normal. Corazón levemente aumentado de tamaño. Catéter venoso central derecho en vena cava superior. Sonda enteral bien situada.

Impresión:
Extenso derrame pleural bilateral mayor a derecha. Focos de condensacion pulmonar bilateral. Ateromatosis cálcica de la aorta.